Hallazgos: Examen técnicamente adecuado, con buena opacificación de la arteria pulmonar y sus ramas principales. No se observan defectos de llene en el árbol arterial pulmonar compatibles con trombos. Tronco de la arteria pulmonar de 30 mm de diámetro. Cámaras cardiacas de tamaño conservado, con relación VD/VI menor a 1. Stent coronario. Ateromatosis aórtica y de vasos supraaórticos. No se observan linfonodos mediastínicos mayores de 10 mm. No se observa derrame pleural ni pericárdico. Árbol traqueo-bronquial principal permeable. Pulmones poco insuflados. No se observa foco de condensación ni nódulos sospechosos. En el esqueleto torácico no se observan lesiones óseas destructivas. Cambios degenerativos dorsales. Disminución de la densidad parenquimatosa hepática
Impresión: Examen sin evidencias de tromboembolismo pulmonar. Leve dilatación del tronco de la arteria pulmonar. Ateromatosis aórtica y de vasos supraaórticos. Esteatosis hepática.